Informe de TC de tórax

Hallazgos:
Árbol traqueo-bronquial principal permeable. Signos de enfermedad intersticial fibrosa con opacidades reticulares, en vidrio esmerilado, bronquiolectasias por tracción y leve panal, de predominio basal sin cambios significativos en comparación a examen previo. En la regiones basales se observa un compromiso peribronquial con engrosamiento y distorsión de la estructura bronquial a este nivel, lo que estaba presente también en estudio previo. Pequeños nódulos con atenuación en vidrio esmerilado centrolobulillares en el segmento medial del LID. Nódulo de 4 mm en el segmento medial del lóbulo medio (imagen 65), sin cambios en comparación a examen previo y nódulo basal derecho de 7 mm (imagen 115), sin variaciones. Opacidad nodular en LM, de 7 mm. No se observa derrame pleural. Corazón de tamaño normal. Grandes vasos mediastínicos de calibre y trayecto normales. Linfonodo paratraqueal inferior derecho de 7 mm, sin cambios en comparación a examen previo. Leve aplastamiento vertebral de T11.

Impresión:
Enfermedad pulmonar fibrosa asociado a colangenopatía, sin cambios en comparación a examen previo. Pequeñas nódulos centrolobulillares basales derechos, de aspecto inflamatorio. Nódulos pulmonares sin variaciones. Aplastamiento parcial del cuerpo vertebral de T11.